TC de tórax
Hallazgos: Examen técnicamente adecuado, con buena opacificación de la arteria pulmonar y sus ramas. No se observan defectos de llene en el árbol arterial pulmonar compatibles con trombos. Tronco de la arteria pulmonar de 22 mm de diámetro. Cámaras cardiacas de tamaño conservado, con relación VD/VI < 1. Grandes vasos mediastínicos sin alteraciones. No se observan linfonodos mediastínicos aumentados de tamaño. Superficies pleurales y pericardio sin alteraciones. Árbol traqueo-bronquial principal permeable. Nódulos centrolobulillares que comprometen principalmente los apices pulmonares y los segmentos basales de los lóbulos inferiores. Atelectasia subsegmentaria basal derecha. Trazas de enfisema centrolobulillar. Esqueleto torácico sin lesiones.
Impresión: Examen sin evidencias de tromboembolismo pulmonar. Nódulos centrolobulillares difusos, que puede corresponder a bronquilitis infecciosa. Trazas de enfisema centrolobulillar.